TC DE TÓRAX
DESCRIPCIÓN DE HALLAZGOS: Árbol traqueo-bronquial principal permeable. Pulmones sin imágenes de condensación ni nódulos sospechosos mayores de 3 mm. Finas bandas atelectásicas en los segmentos basales posteriores. Superficies pleurales y pericardio sin alteraciones. Corazón de tamaño normal. Grandes vasos mediastínicos de trayecto y calibre normales. No se observan linfonodos mediastínicos aumentados de tamaño. Lesión lítica de 4 mm de aspecto no agresivo en el arco posterior de la cuarta costilla izquierda.
IMPRESIÓN DIAGNÓSTICA: Pequeña lesión lítica de la cuarta costilla izquierda, de comportamiento no agresivo, de naturaleza indeterminada. .